INFORME DE TC DE TÓRAX
DESCRIPCIÓN DE HALLAZGOS: Árbol traqueo-bronquial principal permeable. Cambios postquirúrgicos de lobectomía media. Leve disminución del tamaño de la lesión ovalada en relación a las suturas, actualmente mide 27 x 9 mm y presenta mayor gas en su espesor. No se observa focos de condensación ni nódulos sospechosos. No se observa derrame pleural. Corazón de tamaño normal. Pericardio sin alteraciones. Grandes vasos mediastínicos de trayecto y calibre conservados. Algunas placas de ateroma calcificadas aórticas. No se observan adenopatías mediastínicas. Esqueleto torácico sin lesiones destructivas. Calcificaciones mamarias bilaterales sin cambios.
IMPRESIÓN DIAGNÓSTICA: Examen sin evidencia de recidiva ni diseminación torácica.